INFORME DE TC DE TÓRAX

HALLAZGOS:
Arbol tráqueo-bronquial principal permeable. No observo focos de condensación ni nódulos pulmonares. Superficie pleural y pericardio sin alteraciones. Corazón de tamaño normal. Grandes vasos mediastínicos de calibre y trayecto conservado. Vía venosa en tronco venoso braquiocefálico izquierdo. No observo linfonodos mediastínicos aumentados de tamaño. Mínima placa calcificada de arteria coronaria. Esqueleto torácico sin lesiones infiltrativas evidentes.

IMPRESIÓN:
Examen sin evidencias de diseminación intratorácica de primario conocido. Mínima ateromatosis de arterias coronarias.